TC de tórax
Hallazgos: Tráquea y bronquios principales permeables, de calibre y trayecto conservados. Grandes vasos mediastínicos de calibre y trayecto normal. La aorta ascendente mide 30 mm, aorta descendente mide 23 mm. El tronco de la arteria pulmonar mide 27 mm. No se observa linfonodos mediastínicos aumentados de tamaño. En el espesor de los músculos esternocleidomastoideos y extendiéndose luego hacia caudal a través del espacio visceral hasta comprometer el mediastino ántero-superior se observa un aumento de la densidad del tejido adiposo asociado a la presencia de burbujas de aire en su espesor, no determinando una colección bien delimitada. En el segmento apical y posterior del lóbulo superior derecho, hacia las porciones más posteriores se observan algunas finas bandas parenquimatosas y aumento de densidad en vidrio esmerilado., con aspecto de disminución de volumen y leves cambios inflamatorios. Atelectasias subsegmentarias en el segmento lateral del lóbulo medio. Fenómenos atelectásicos en segmentos basales de ambos lóbulos inferiores. No se observa derrame pleural ni neumotórax. El examen en ventana ósea no evidencia alteraciones. En segmentos visibles de la columna sin alteraciones.
Impresión diagnóstica: Flegmón cervical que compromete los espacios viscerales y se extiende hacia el mediastino ántero-superior.